HALLAZGOS: Vía aérea principal permeable. Engrosamiento bronquial difuso. No se observa focos de condensación. Los nódulos y masas pulmonares bilaterales de distribución aleatoria ya conocidos presentan un marcado realce irregular y heterogéneo. Persiste el engrosamiento intersticial liso axial y periférico asociado opacidades parcheadas bilaterales en vidrio esmerilado. Derrame pleural laminar derecho e izquierdo leve. Engrosamiento pleural nodular bilateral en ambas bases pulmonares, con un área de mayor engrosamiento en el aspecto basal posteromedial del lóbulo inferior izquierdo. Grandes vasos mediastínicos de calibre conservado. Arteria subclavia derecha aberrante, como variante anatómica. Ateromatosis mixta de la aorta y de vasos supraaórticos. Tronco la arteria pulmonar y ramas principales derecha e izquierda permeables, no identificando defectos de llene sugerentes de trombos en este estudio no dirigido. La masa de mayor tamaño del lóbulo medio, impresiona amputar una de las ramas subsegmentarias de la arteria pulmonar. Adenopatías paratraqueal inferior derecha, hiliares bilaterales y subcarinales, también muestran un marcado realce con el uso de contraste, algunas con centro de menor densidad, posiblemente necrótico. Resto sin cambios.
IMPRESIÓN: Nódulos y masas pulmonares bilaterales de aspecto metastásico. Engrosamiento pleural nodular y adenopatías mediastínicas e hiliares que impresionan de origen secundario. Compromiso intersticial pulmonar bilateral, que puede corresponder a congestión y/o a linfangitis. Resto del estudio sin nuevos hallazgos.